INFORME DE TC DE TÓRAX

DESCRIPCIÓN DE HALLAZGOS:
Árbol tráqueo-bronquial principal permeable. Grandes vasos mediastínicos de trayecto y calibre normal. Pulmones bien insuflados, sin sombras de condensación ni nódulos. No se observa derrame pleural. Linfonodo hiliar derecho aumentado de tamaño, mide 2,1 cm de diámetro. Corazón de tamaño normal. Cateter de quimioterapia con su extremo distal en vena cava superior.

IMPRESIÓN:
Adenopatía hiliar derecha.